Hallazgos:
Vía aérea central permeable. Pulmones poco insuflados, sin imágenes de condensación. Ganglio calcificado en el hilio derecho de aspecto residual. No observo adenopatías mediastínicas. Corazón y vasos mediastínicos son de calibre y trayecto normal. No hay alteraciones significativas de la pleura, ni el pericardio.

Impresión:
Sin hallazgos de significado patológico especifico